TOMOGRAFÍA COMPUTADA DE TÓRAX

HALLAZGOS:
Tráquea y bronquios principales permeables, de calibre normal. Tubo traqueal bien posicionado. Catéter venoso central yugular derecho con extremo distal en la vena cava superior. Sonda enteral con extremo distal en estómago. Ascenso del hemidiafragma derecho. Atelectasia de los segmentos basales del lóbulo inferior derecho y atelectasias subsegmentarias del lóbulo inferior izquierdo. Bandas de aspecto cicatricial en el lóbulo superior derecho. Derrame pleural mínimo bilateral, No se observa linfonodos mediastínicos mayores de 10 mm. Dilatación del tronco de la arteria pulmonar (mide 39 mm) y de arterias intrapulmonaresDilatación del VD y bi auricular.. Placas parietales calcificadas en vasos coronarios. .Como variante anatomica se identifica vena cava superior izquierda persistente. Restante grandes vasos mediastínicos de calibre normal. Espondilosis. Cambios post mastectomía izquierda. Signos de edema en pared toracoabdominal derecha.

IMPRESIÓN DIAGNÓSTICA:
Atelectasia opacidad de los segmentos basales del LID secundario a ascenso diafragmático. Mínimo derrame pleural bilateral. Signos de hipertensión pulmonar. Cardiomegalia. Vena cava superior izquierda persistente. Ateromatosis coronaria.